TC de tórax

Descripción de hallazgos:
Estabilidad de la disección aórtica conocida, se extiende desde el arco aórtico, distal al origen de la subclavia izquierda hasta la arteria iliaca externa izquierda, presenta falso lumen permeable y puntos de reentrada, sin cambios. No se identifica trombosis, signos de rotura ni dilatación aneurismática significativa. Los troncos supraaórticos y arteria renal izquierda se originan del lumen falso, se encuentran permeables y sin signos de disección. Las ramas viscerales de la aorta abdominal se encuentran permeables y tampoco exhiben signos de disección. No se identifican defectos de llene en el árbol arterial pulmonar sugerentes de trombos. Corazón aumentado de tamaño. Prótesis valvular aórtica y de aorta ascendente. No se observa colecciones perivalvulares ni derrame pericárdico. Persiste la colección mediastínica anterior extrapericárdica, mide 97 mm en sus diámetro mayor, sin cambios. No se observa derrame pleural ni neumotórax. No se identifican adenopatías mediastínicas. Árbol traqueo-bronquial principal permeable. Pulmones sin focos de condensación ni nódulos de aspecto sospechosos. Áreas de retículo en zona declive probablemente por fenómenos hipoventilatorios. Bronquiolectasias y mínimos cambios fibróticos en el segmento superior del lóbulo inferior izquierdo, sin cambios. Resto del estudio sin variaciones significativas para consignar.

Impresión:
Disección aórtica Stanford A operada, con estabilidad de la disección residual. Colección líquida mediastínica anterior, sin cambios. Cardiomegalia. Resto del estudio sin variaciones significativas.